TC DE TÓRAX
DESCRIPCIÓN DE HALLAZGOS: Se obtiene contraste adecuado de la arteria pulmonar hasta ramas segmentarias. No se observa defectos de llene sugerentes de trombo. Camaras cardíacas de tamaño normal. Calcificaciones en arterias coronarias Bandas atelectasicas subsegmentarias en los lobulos inferiores. No se observa derrame pleural.
IMPRESIÓN: Sin evidencias de tromboembolía pulmonar.